TC de tórax

Hallazgos:
Engrosamiento parietal concéntrico de la aorta torácica desde la raíz aórtica, comprometiendo arco y aorta descendente hasta el nivel de la vena pulmonar inferior derecha, con extensión al segmento proximal de los troncos supraaórticos, que realza con el medio de contraste y alcanza un espesor máximo de 7 mm a nivel del arco. Este engrosamiento también compromete el tracto de salida del VD, el tronco pulmonar y el origen de sus ramas principales, con un espesor de 7 mm. El tronco arterial pulmonar se encuentra permeable, presenta un diámetro mínimo de 18 mm. Severa disminución de calibre del origen de las arterias pulmonares, la derecha tiene un diámetro mínimo de 3,4 mm y la izquierda de 4,7 mm, con dilatación post estenótica. No se observa defectos de llene en el árbol arterial pulmonar sugerentes de trombos. Marcado aumento de tamaño de las cámaras cardíacas derechas, con leve desviación del septo interventricular hacia la izquierda. No se observa derrame pericárdico. Aorta torácica permeable y de calibre normal. Orígenes de troncos supraaórticos permeables. Dilatación de arteria bronquial hasta 4 mm en el arco aórtico distal, para dirigirse principalmente al hilio pulmonar derecho. Linfonodos mediastínicos menores de 10 mm. Pequeña hernia hiatal por deslizamiento. Tiroides de parénquima algo heterogéneo. Vía aérea principal permeable. No se observa focos de condensación ni nódulos pulmonares sospechosos. Leve enfisema pulmonar paraseptal. Leve derrame pleural derecho, con discreto realce de las hojas pleurales. Esqueleto torácico sin lesiones destructivas.

Impresión diagnóstica:
Engrosamiento parietal de grandes vasos del mediastino con estenosis severa del origen de las arterias pulmonares, de aspecto inflamatorio. Cardiomegalia, con dilatación de cámaras derechas. Dilatación de arterias bronquiales. Leve derrame pleural derecho, posiblemente exudado. Leve enfisema pulmonar.